Informe de TC de tórax

Descripción de hallazgos:
Examen técnicamente adecuado, con buena opacificación de la arteria pulmonar y sus ramas; presenta atenuación de 380 UH a nivel del tronco pulmonar. No se observan defectos de llene en el árbol arterial pulmonar compatibles con trombos. Tronco de la arteria pulmonar de 20 mm de diámetro. La Aorta ascendente mide 30 mm y la Aorta torácica descendente mide 20 mm. Cámaras cardiacas de tamaño conservado, con relación VD/VI < 1. Grandes vasos mediastínicos sin alteraciones. No se observan linfonodos mediastínicos aumentados de tamaño. Superficies pleurales y pericardio sin alteraciones. Árbol traqueo-bronquial principal permeable. Pulmones adecuadamente insuflados, sin imágenes de condensación ni nódulos. Esqueleto torácico sin lesiones traumáticas ni infiltrativas evidentes. Aumento difuso de la glándula tiroides, mide hasta 24 de diámetro AP.

Impresión:
Examen sin evidencias de tromboembolismo pulmonar agudo Signos tomográficos de bocio tiroideo difuso